Tomografía computada de tórax
Hallazgos: Examen técnicamente adecuado, con buena opacificación de la arteria pulmonar y sus ramas. No se observan defectos de llene en el árbol arterial pulmonar compatibles con trombos. Tronco de la arteria pulmonar de 24 mm de diámetro. Cámaras cardiacas de tamaño conservado, con relación VD/VI < 1. Grandes vasos mediastínicos de trayecto y calibre conservados. Leve ateromatosis cálcica del arco aórtico. Marcapaso bicameral ubicado en hemitórax izquierdo, con electrodos con extremos distales en aurícula y ventrículo derechos. No se observan linfonodos mediastínicos aumentados de tamaño. Superficies pleurales y pericardio sin alteraciones. Árbol traqueo-bronquial principal permeable. Atelectasias subsegmentarias en ambos lóbulos inferiores y lóbulo medio. No se observan imágenes de condensación ni nódulos sospechosos. Pequeña hernia diafragmática posterior derecha con contenido adiposo. Fractura antigua de la porción lateral del 5° arco costal derecho. Cambios degenerativos de columna dorsal.
Impresión diagnóstica: Examen sin evidencias de tromboembolismo pulmonar. Ateromatosis aórtica. Atelectasias subsegmentarias bibasales. Hernia diagramática posterior derecha. Fractura antigua del 5° arco costal derecho.